Informe de TC de tórax
Hallazgos: Catéter de quimioterapia ingresando por subclavia izquierda con su extremo distal en vena cava superior. Arteria pulmonar y sus ramas lobares y segmentarias permeables, de calibre y trayecto conservados, sin imágenes intraluminales sugerentes de trombos. Aorta de trayecto y calibre conservado. Cavidades cardíacas de características habituales. No observo linfonodos mediastinicos aumentados de tamaño. Tráquea y bronquios principales permeables. Pulmones no presentan nódulos ni focos de condensación.
Impresión: Exámen sin evidencias de tromboembolismo pulmonar.